Tomografía computada de tórax
Hallazgos: Árbol traqueo-bronquial principal permeable. Foco de relleno alveolar centrado en la língula con algunas imágenes de broncograma aéreo en la periferia asociado a áreas con aspecto en vidrio esmerilado, de distribución peribronquial, hacia cefálico. La región central del foco de condensación n se visualiza broncograma aéreo y se observan algunas zonas de borde convexo que podrían estar en relación a una masa subyacente. No observo cavitaciones. En el LII y en menor medida el LID también se observa áreas de vidrio esmerilado. Atelectasias subsegmentarias bibasales. Leve derrame pleural izquierdo. Pericardio sin alteraciones. Corazón de tamaño normal. Grandes vasos mediastínicos de trayecto y calibre normales. El tronco de la arteria pulmonar mide 28 mm de diámetro.. No se observan linfonodos mediastínicos mayores de 10 mm. Esqueleto torácico sin lesiones traumáticas ni destructivas evidentes.
Impresión: Foco de relleno alveolar centrado en la língula sugerente de foco de condensación asociado a áreas de vidrio esmerilado, muy probablemente secundarias a un proceso inflamatorio infeccioso. No es posible descartar la presencia de una lesión sólida subyacente. Se sugiere controlar. Derrame pleural izquierdo de leve cuantía.